Informe de TC de tórax

Descripción de hallazgos:
Aorta torácica de calibre y trayecto conservados en todos sus segmentos evaluados, no se identifican dilataciones aneurismáticas, focos de estenosis ni flaps de disección en las porciones evaluadas. Tronco de la arteria pulmonar de 25 mm de diámetro. Corazón de tamaño normal. Linfonodos mediastínicos de tamaño normal. Superficies pleurales y pericardio sin alteraciones. Árbol traqueo-bronquial principal permeable. Pulmones adecuadamente insuflados, sin imágenes de condensación ni nódulos. Esqueleto torácico sin lesiones. Incidentalmente se visualizan signos de colelitiasis.

Impresión:
Examen sin evidencias de flaps de disección, dilataciones aneurismáticas ni ocos de estenosis. Signos de colelitiasis.